INFORME DE TC DE TÓRAX

HALLAZGOS:
Vía aérea principal permeable. Pulmones parcialmente insuflados. Focos parcheados de vidrio esmerilado en todos los lóbulos pulmonares, algunos de morfología redondeada. Imágenes de aspecto atelectásico bibasales y en língula. No se identifica derrame pleural ni neumotórax. Corazón de tamaño normal. Sin derrame pericárdico significativo. Grandes vasos mediastínicos de trayecto y calibre normales. Tenues calcificaciones en arterias coronarias. No se observan adenopatías mediastínicas. Esqueleto torácico sin lesiones de aspecto agresivo.

IMPRESIÓN DIAGNÓSTICA:
Focos aislados de vidrio esmerilado, con un patrón altamente sugerente de neumonía COVID-19. Tenue ateromatosis coronaria.